Tomografía computada de tórax

Hallazgos:
Árbol traqueo-bronquial principal permeable. Focos de condensación múltiples en todos los lóbulos, el más extenso en el lóbulo medio, rodeados de nódulos centrolobulillares, algunos de ellos con atenuación en vidrio esmerilado y con disposición en “árbol en brote”. No se observa derrame pleural. Corazón de tamaño normal. Leve derrame pericárdico. Leve dilatación de la arteria pulmonar, mide 31 mm. Pequeñas placas ateromatosas calcificadas en aorta. No se observan adenopatías mediastínicas por criterio de tamaño. Esqueleto torácico sin lesiones traumáticas ni destructivas. Disminución de atenuación del parénquima hepático, reflejando infiltración grasa. Riñones marcadamente disminuida de tamaño, compatibles con el antecedente clínico.

Impresión:
Neumonía multifocal. Leve derrame pericárdico. Leve dilatación de la arteria pulmonar. Mínima ateromatosis aórtica. Esteatosis hepática.